TC de tórax

Descripción de hallazgos:
Árbol traqueo-bronquial principal permeable. Parénquima pulmonar sin imágenes de condensación, ni nódulos sospechosos: Hernia de Bochdalek izquierda. Pericardio sin alteraciones. Corazón y grandes vasos mediastínicos sin alteraciones. Linfonodos de tamaño conservado. No se observan lesiones óseas traumáticas ni destructivas.

Impresión:
Estudio sin evidencias de diseminación torácica.